TC DE TÓRAX
HALLAZGOS: Árbol tráqueo-bronquial principal permeable. Persisten las opacidades reticulares subpleurales bilaterales asociadas a bronquiectasias por tracción. Enfisema paraseptal de lóbulos superiores, mayor a izquierda, sin cambios. El nódulo del segmento anterior del LSD que se controla no muestra variaciones significativas. Actualmente mide 23 mm. No se observa derrame pleural ni neumotórax. Grandes vasos mediastínicos de trayecto y calibre normal. Placas de ateroma calcificadas aórticas y en las arterias coronarias. Corazón de tamaño normal. Linfonodo calcificado prevascular. No hay linfonodos mayores a 10 mm. No hay lesiones óseas destructivas.
IMPRESIÓN DIAGNÓSTICA: Nódulo sólido en el LSD de aspecto sospechoso, sin cambios significativos. Enfermedad pulmonar intersticial fibrosa asociada a leve enfisema, sin cambios. Ateromatosis aórtica y coronaria.